TOMOGRAFÍA COMPUTADA DE TÓRAX
HALLAZGOS: Artefacto en movimiento. Vía aérea central permeable. Ascenso del hemidiafragma izquierdo. Patrón de atenuación en mosaico pulmonar bilateral asociado a leve engrosamiento septal de predominio en lóbulos inferiores y del intersticio axial. Leve derrame pleural bilateral asociado a fenómenos atelectásicos de los lóbulos inferiores. No se observa neumotórax. Aorta torácica de calibre conservado, con extensas placas de ateroma calcificadas parietales y en troncos supraaórticos. El tronco de la arteria pulmonar mide 36 mm. Corazón aumentado de tamaño. Calcificaciones en arterias coronarias. Extensas calcificaciones en el plano valvular mitral. Prótesis valvular aórtica y tricuspidea. No se observa derrame pericárdico. Linfonodos mediastínicos paratraqueales superiores e inferiores bilaterales y prevasculares aumentados de tamaño hasta 13 mm en la región paratraqueal derecha. Alambres de cerclaje de esternotomía continuos.
IMPRESIÓN DIAGNÓSTICA: Cardiomegalia. Signos de edema pulmonar intersticial e hipertensión pulmonar. Leve derrame pleural bilateral. Linfonodos mediatínicos levemente aumentados de tamaño. Ateromatosis cálcica aórtica y de arterias coronarias.